TOMOGRAFÍA COMPUTADA DE TÓRAX
HALLAZGOS: Adecuada opacificación de aorta torácica. En comparación con examen previo persiste flap de similar extensión. Troncos supraaorticos permeables sin evidencias de extensión del flap de disección a su lumen. Existe aumento de calibre de la raíz de la aorta y del tercio medio de la aorta ascendente en comparación con ultimo control (2, 8 a 3,2 cm y 4,8 a 5,3 cm respectivamente). Existe importante disminución del calibre del lumen verdadero, con un colapso casi completo del este a nivel toracoabdominal y abdomen proximal. Ya no se observa hemopericardio y el catéter de drenaje subxifoideo se encuentra bien posicionado. Corazón muestra hipertrofia del ventrículo izquierdo. Tronco de la arteria pulmonar y sus ramas permeables. Vía venosa central ingresando por vía subclavia izquierda con extremo distal a nivel de la rama interlobar derecha. Árbol tráqueo-bronquial principal permeable. Bronquios interlobar derecho y segmentarios para el lóbulo inferior derecho ocupados por secreciones. Derrame pleural bilateral mayor a derecha, moderadamente hiperdenso (20-30 UH), probablemente con componente hemático. Condensaciones atelectásicas bilaterales, de leve mayor cuantía que en examen previo. Tubo oro-traqueal a 3,3 cm de la carina.
IMPRESIÓN: Control de disección aórtica tipo A con aumento de la dilatación de la aorta ascendente a nivel de la raíz y de su tercio medio, con disminución del lumen verdadero en comparación con examen previo. Derrame pleural bilateral con probable componente hemático, asociado a condensaciones atelectásicas mayor a derecha de leve mayor cuantía que en ultimo control.